Hallazgos: Al comparar con estudio previo a aumentado el derrame pleural derecho, tabicado, con un lóculo de mayor tamaño que se dispone principallmente en la región posterior y otro en la región superior. El derrame de la región basal no presenta cambios significativos. El catéter de drenaje en la región basal no ha cambiado de posición. Neumotórax tabicado en la región inferior y leve en la región anterior y apical. Condensación y disminución de volumen del lóbulo inferior derecho. Atelectasia parcial del lóbulo medio. En el hemitórax izquierdo se observa opacidades de aspecto atelectásica en el lóbulo inferior. Grandes vasos mediastínicos y corazón sin cambios. Derrame pericárdico sin variaciones.
Impresión: Derrame pleural derecho tabicado que ha aumentado al comparar con estudio previo. Neumotórax leve.